Tomografía computada de tórax

Hallazgos:
tráquea y bronquios principales permeables. Alteración de la arquitectura pulmonar caracterizada por opacidad en vidrio esmerilado, y reticular fina de predominio subpleural, basal, asociado a bronquiectasias por tracción. Opacidades nodulares en ambos lóbulos inferiores, la de mayor tamaño de 5 mm en lóbulo inferior izquierdo (imagen 113). Múltiples adenopatías paratraqueales, subcarinales y en los hilios pulmonares no confluentes, alguna con calcificación puntiforme. La aorta torácica de calibre normal, con moderada calcificación del arco. Corazón, arteria pulmonar de tamaño conservado. No observo lesión ósea traumática ni destructiva, secuela de fractura esternal.

Impresión:
Alteración pulmonar intersticial, con elementos de fibrosis y patrón no consistente con UIP. Poliadenopatías hiliares y mediastínicas. Múltiples opacidades nodulares en lóbulos inferiores, indeterminadas.